INFORME DE TC DE TÓRAX

HALLAZGOS:
Se obtuvo adecuada representación del tronco de la arteria pulmonar,el cual es de calibre normal, permeable, al igual que las ramas intrapulmonares, no observando ramas ocluidas ni estenóticas. Tráquea y bronquios principales permeables. No observo adenopatías mediastínicas, hiliares ni en las regiones supraclaviculares. La aorta torácica muestra moderada calcificación. Pericardio fino, sin derrame. Pulmones adecuadamente insuflados, sin imágenes de condensación ni lesiones sugerentes de un infarto. Finas atelectasias en lóbulos inferiores, y lóbulo medio. Disminución de altura de la plataforma superior de T12.

IMPRESIÓN:
Sin evidencias de tromboembolismo pulmonar actual. Ateromatosis cálcica aortocoronaria.